Descripción de hallazgos: Árbol tráqueo-bronquial principal permeable. Grandes vasos mediastínicos de trayecto y calibre normales, con pequeña imagen hipodensa irregular de 9 mm en el margen superolateral del arco aórtico, compatible con un pequeño trombo. Pulmones bien insuflados, sin imágenes de condensación ni nódulos. No se observa derrame pleural. No se observa linfonodos mediastínicos aumentados de tamaño. Corazón de tamaño normal. El esqueleto torácico no muestra lesiones de aspecto agresivo.
Impresión: Examen sin hallazgos sugerentes de diseminación torácica. Placa aterosclerótica en el cayado con un pequeño trombo adherido.